TC de tórax
Hallazgos: Aorta ascendente, arco aórtico y aorta descendente de trayecto y calibre normales. Leve ateromatosis aortica. Las medidas de la aorta son las siguientes · Aorta ascendente: 32 mm · Arco aórtico: 25 mm. · Aorta descendente: 23 mm. Troncos arteriales supraaórticos permeables. No se observan defectos de llene en el árbol arterial pulmonar compatibles con trombos. Tronco de la arteria pulmonar de 28 mm de diámetro. Relación VD/VI < 1. Ambos valores en rango normal. Corazón de tamaño normal. No se observa derrame pericárdico. Linfonodos mediastínicos de tamaño conservado. No se observa derrame pleural. Árbol traqueo-bronquial principal permeable. Pulmones adecuadamente insuflados, sin imágenes de condensación. Nódulo pulmonar de 5 mm en el segmento lingular superior. Esqueleto torácico sin alteraciones significativas. Hígado de densidad disminuida.
Impresión: Leve ateromatosis aórtica. Nódulo pulmonar izquierdo de naturaleza indeterminada. Esteatosis hepática.